TOMOGRAFÍA COMPUTADA DE TÓRAX

HALLAZGOS:
Aorta ascendente es de calibre y trayecto normal, mide 2,2 en plano valvular, 3,7 cm. En senos de valsalva y 3,1 cm. la porción tubular. Arco proximal de calibre normal. En el tercio distal del arco, pared inferior, se identifica dilatación sacular parcialmente trombosada, mide 19 x 30 x 37 mm en los diámetros cráneo-caudal, transversal y anteroposterior respectivamente. El cuello mide 16 x 25 mm. no hay paso de medio de contraste de la aorta a la arteria pulmonar. Finas placas ateromatosas calcificadas en cara inferior del arco aórtico aorta ascendente. Ateromatosis del origen de las subclavias, estenosis de un 70% en origen de subclavia izquierda. Arteria pulmonar de trayecto y calibre normal. Leve indentacion de su cara craneal por aneurisma descrito. Corazón de tamaño normal. Árbol tráqueo-bronquial principal permeable. Nódulos pulmonares bilaterales, los de mayor tamaño se ubica en los segmento medial del lóbulo medio, posterior del LSD y língula, de 6 mm cada uno. Nódulo calcificado de 4 mm en la língula. Opacidades lineales subpleurales bibasales que pueden corresponder a fenómenos de hipoventilación. No se observa derrame pleural. No se observa linfonodos mediastínicos aumentados de tamaño. Pequeño nódulo tiroideo derecho. Pequeña lesión focal esplénica, de aspecto quístico, mide 11mm.

IMPRESIÓN DIAGNÓSTICA:
Aneurisma del ducto arterioso, parcialmente trombosado. Nódulos pulmonares bilaterales de aspecto indeterminado. Moderado enfisema pulmonar. Estenosis significativa del origen de la subclavia izquierda.